TC de tórax

Hallazgos:
Árbol tráqueo bronquial principal permeable. No se observan imágenes de condensación, derrame pleural ni neumotórax. Pequeños nódulos pulmonares de hasta 3 mm en los segmentos anterior del lóbulo superior derecho y superior del lóbulo inferior derecho, algunos de ellos subpleurales. No se observan linfonodos mediastínicos aumentados de tamaño. Grandes vasos mediastínicos de calibre normal. La aorta ascendente mide 33 mm y el tronco de la arteria pulmonar 25 mm. Esófago con contenido líquido en su interior. Nódulos hipodensos tiroideos bilaterales de hasta 12 mm a derecha. Pequeña hernia diafragmática basal posterior derecha, de contenido adiposo.

Impresión diagnóstica:
Pequeños nódulos pulmonares derechos, de carácter inespecífico. Nódulos tiroideos que se sugiere caracterizar con ecografía.